TC DE TÓRAX

HALLAZGOS:
Examen técnicamente adecuado, con buena opacificación de la arteria pulmonar y sus ramas. Defectos de llene bilaterales compatibles con trombos de aspecto agudo que compromete todos los segmentos del lóbulo superior e inferior derechos, el segmento anterior del lóbulo superior izquierdo y todos los segmentos basales del lóbulo inferior izquierdo. Tronco de la arteria pulmonar de 28 mm de diámetro con una relación Ap/Ao < 1. Cámaras cardiacas de tamaño conservado, con relación VD/VI < 1. Grandes vasos mediastínicos sin alteraciones. No se observan linfonodos mediastínicos aumentados de tamaño. Superficies pleurales y pericardio sin alteraciones. Árbol traqueo-bronquial principal permeable. Pulmones sin imágenes de condensación ni nódulos. Atelectasias subsegmentarias bibasales. Esqueleto torácico sin lesiones. Signos de gastrectomía parcial.

IMPRESIÓN:
Tromboembolismo pulmonar agudo bilateral multisegmentarios sin signos de sobrecarga ventricular. Atelectasias subsegmentarias bibasales.